Tomografía computada de tórax
Antecedentes. Síndrome de Budd Chiari. Se compara con tomografía de 29 de septiembre de 2018. Hemos. Vía aérea principal permeable. Moderado derrame pleural derecho y leve izquierdo, con densidad de agua, sin signos de organización, de mayor cuantía que en examen previo. Atelectasia parcial del lóbulo medio y lóbulo inferior izquierdo y de gran parte del lóbulo inferior derecho. No se observa condensaciones ni nódulos sospechosos. Tampoco neumotórax. Grandes vasos mediastínicos permeables y de calibre conservado. Corazón de tamaño normal, no se observa derrame pericárdico. No hay representación de la vena yugular interna izquierda, lo que sugiere trombosis crónica. Calcificaciones aortocoronarias. Catéter epicutáneo izquierdo con extremo distal en vena cava superior. Acuñamiento de cuerpo vertebral dorsal medio, sin cambios.
Impresión: Aumento del derrame pleural. Resto sin cambios.